INFORME DE TC DE TÓRAX
DESCRIPCIÓN DE HALLAZGOS: Neumonía más hemotórax izquierdo, insuficiencia renal crónica en hemodiálisis, desfibrilador, fracción de eyección 25%. Hallazgos. Tráquea permeable, con tubo a 23 mm de la carina. Oclusión completa por contenido hipodenso del bronquio para el lóbulo inferior izquierdo. Atelectasia completa del lóbulo inferior izquierdo y parcial del lóbulo inferior derecho. Extensos focos de relleno alveolar que comprometen gran parte del lóbulo superior izquierdo, los segmentos apical y posterior del lóbulo superior derecho y otros más pequeños en el lóbulo inferior derecho y lóbulo medio. Moderado derrame pleural derecho con densidad de agua y también moderado a izquierda, este último, con engrosamiento y realce de las hojas pleurales, contenido heterogéneo de mayor densidad en la región declive y burbujas de gas en su interior, además de un pequeño lóculo anterior de 12 mm de espesor Grandes vasos mediastínicos permeables. Calcificaciones parietales aórticas y en los troncos supraaórticos. Adenopatías cervicales inferiores, paratraqueal superior derecha, paraaórticas, subaórticas, subcarinales, paracardíacas izquierdas e hiliares bilaterales de hasta 16 mm. Nódulo calcificado periférico en lóbulo superior derecho, benigno. Sin lesiones óseas de carácter agresivo. Alambres de esternotomía continuos. Electrodos epicárdicos. Fractura angulada y parcialmente consolidada del tercer arco costal anterior izquierdo, adyacente a la unión costocondral. Fractura no desplazada del quinto arco costal anterior izquierdo. Corazón de tamaño aumentado. Calcificaciones coronarias. No se observa derrame pericárdico. Catéter yugular derecho con extremo distal en aurícula derecha. Imagen hipodensa excéntrica en la vena yugular, proximal del catéter, que puede corresponder a artefacto de flujo a pequeño trombo. Marcapasos en región pectoral izquierda, con extremos de electrodos en orejuela derecha, VD VI a través del seno coronario. Aumento de densidad de partes blandas de la pared torácica posterolateral izquierda, con un trayecto que alcanza el plano cutáneo, posiblemente en relación a trayecto de tubo antiguo.
IMPRESIÓN DIAGNÓSTICA: Hallazgos compatibles con neumonía multifocal. Derrame pleural izquierdo complicado, con características sugerentes de exudado y contenido hemático. Moderado derrame pleural derecho no complicado. Adenopatías mediastínicas. Ateromatosis aortocoronaria. Atelectasia lobar inferior izquierda con signos de obstrucción bronquial por contenido endoluminal.